Informe de TC de tórax

Hallazgos:
Acentuada ateromatosis coronaria calcificada. Aorta torácica y troncos supraaórticos de trayecto y calibre conservados, los cuales presentan moderada ateromatosis calcificada, con tenues placas en la aorta ascendente, las placas de mayor densidad se ubican en el arco y aorta descendente. Escasas calcificaciones en el anillo valvular aórtico. Cardiomegalia. Leve derrame pericárdico. No se observa adenopatías hiliares o mediastínicas. Tráquea y bronquios principales permeables. Condensación y vidrio esmerilado peribroncovascular izquierdo en el lóbulo superior asociado a bandas parenquimatosas retractiles y leve dilatación bronquiolar. Atelectasia parcial del lóbulo inferior derecho, con imágenes lineales hiperdensas en su interior y atelectasias subsegmentarias bilaterales. Engrosamiento liso de algunos septos interlobulillares bilaterales. Pequeñas opacidades pleuropulmonares retráctiles en el segmento anterior del lóbulo superior derecho. Quiste aéreo aislado lingular de 15 mm. Moderado derrame pleural y cisural bilateral, de mayor cuantía a derecha. Esqueleto torácico sin alteraciones significativas. Pequeña hernia hiatal. Colelitiasis.

Impresión:
Cardiomegalia con algunos signos de edema pulmonar. Moderado derrame pleural bilateral y leve pericárdico. Ateromatosis cálcica de aortocoronaria y de troncos supraaórticos. Condensación retráctil del lóbulo superior izquierdo, que puede ser secuelar. Colelitiasis. Hernia hiatal.